Hallazgos: Vía aérea principal permeable. Engrosamiento de las paredes bronquiales, de predominio basal y algunas impactaciones mucosas de la vía aérea distal. No se observa focos de condensación ni nódulos pulmonares sospechosos. No se identifica derrame pleural. Grandes vasos mediastínicos permeables y de calibre conservado. Placas de ateroma parcialmente calcificadas aórticas. Calcificación del plano valvular aórtico. Corazón de tamaño normal. No se observa derrame pericárdico. Hernia hiatal por deslizamiento. Persiste adenopatía retrotraqueal de 13 mm, sin cambios significativos (previo 14 mm). Ha aparecido una adenopatía hiliar derecha de 11 mm (imagen 162, serie 2). Esqueleto torácico sin lesiones infiltrativas. Pequeña imagen con densidad metálica en el plano muscular de la pared torácica inferior derecha.
Impresión diagnóstica: Aparición de pequeña adenopatía hiliar derecha y estabilidad de adenopatía retrotraqueal. Ateromatosis aórtica.